HALLAZGOS:
Tráquea y bronquios principales permeables. No se observan focos de condensación ni nódulos pulmonares sospechosos. Finas bandas atelectásicas subsegmentarias bibasales. No se observa derrame pleural. Grandes vasos mediastínicos de calibre habitual. Mínima ateromatosis parcialmente calcificada aórtica. Corazón de tamaño normal, sin derrame pericárdico. No se observa linfonodos mediastínicos mayores a 10 mm. Hernia hiatal con ascenso del fondo y parte del cuerpo gástrico, que se encuentra distendido por líquido, midiendo aproximadamente 60 x 33 mm en sus ejes principales. Estructura ósea sin lesiones de aspecto agresivo.

IMPRESIÓN DIAGNÓSTICA:
Hernia hiatal. Mínima ateromatosis aórtica.